Informe de TC de tórax

Hallazgos:
Árbol traqueo-bronquial principal permeable. Leve hidroneumotórax derecho, con derrame laminar. Tubo de drenaje que ingresa por aspecto ántero-inferior de la pared torácica discurriendo por la cisura menor hasta con el extremo en el aspecto lateral del mediastino superior derecho. No se demostró bulas subpleurales. Opacidades en banda bibasales mayores a derecha, también algunas en segmento medial del lóbulo medio. No se observan nódulos mayores a 3 mm. No se observan linfonodos mediastínicos aumentados de tamaño. Corazón de tamaño normal. Pericardio sin alteraciones. Grandes vasos mediastínicos de trayecto y calibre normales. Esqueleto torácico sin alteraciones. Leve enfisema de partes blandas paravertebral derecho.

Impresión:
Hidroneumotórax derecho de leve a moderada cuantía. Bandas atelectásicas bibasales y en lóbulo medio.